TC DE TÓRAX
HALLAZGOS: Moderado enfisema de partes blandas en hemitórax izquierdo y cervical bilateral. Moderado neumomediastino. No hay signos de compromiso de los grandes vasos mediastinicos ni de sus ramas principales, los cuales son de trayecto y calibre conservados, permeables. Corazón de tamaño normal. Pericardio sin alteraciones. Derrame pleural izquierdo leve, de contenido líquido. No se observa neumotórax. Tubo de drenaje pleural en hemitórax izquierdo situado en la región apical. Árbol traqueo-bronquial principal permeable. No se identifican imágenes de condensación ni nódulos mayores a 4 mm. Atelectasia parcial del lòbulo inferior izquierdo. No se observan linfonodos mediastínicos aumentados de tamaño. Fractura del aspecto posterior del cuerpo vertebral de T12, con pequeño fragmento fragmento óseo laminar de 1,5 mm desplazado 3 mm hacia posterior hacia el canal raquídeo. Fractura costal del arco anterior de la primera costilla izquierda, no desplazada.
IMPRESIÓN DIAGNÓSTICA: Fractura del cuerpo vertebral de T12 según lo descrito. Fractura costal izquierda. Derrame pleural izquierdo leve. Neumomediastino Moderado enfisema de partes blandas cervical y toràcico izquierdo.